Informe de TC de tórax
Hallazgos: En el lóbulo inferior izquierdo se observa una masa de aspecto neoplásico que mide 9,9 x 9,3 cm. de diámetro, lobulada, con extensas áreas de menor densidad en su espesor que sugieren necrosis y una pequeña área de cavitación. Esta masa presenta contornos lobulado, contacta con la superficie diafragmática y la pleura en su región lateral. Se observa moderado derrame pleural a este mismo lado y al menos dos nódulos pleurales que miden 1,6 y 1 cm. de diámetro. El parénquima pulmonar reconocible del lóbulo inferior izquierdo está atelectásico. Los bronquios para el lóbulo inferior se aprecian disminuidos de calibre, sin imágenes endoluminales. Adenopatías periesofágicas, la mayor de ellas de 11 mm. También se observa un linfonodo en la ventana aorto pulmonar aumentado de tamaño que mide 13 mm. En el pulmón derecho y el lóbulo superior izquierdo no se observan alteraciones. Grandes vasos de calibre y configuración normal. Corazón de tamaño conservado. En el abdomen destaca un nódulo suprarrenal derecho de 3,5 cm. de diámetro, de aspecto levemente heterogéneo y que aumenta progresivamente de densidad con el uso de contraste endovenoso. El lúmen de la vena cava inferior se observa ocupado por un trombo que parece continuarse y estar relacionado con la lesión suprarrenal. Lesión focal hepática adyacente a la vena cava de 2,9 cm. de diámetro, hipervascular.
Impresión diagnóstica: Masa pulmonar en el lóbulo inferior izquierdo de aspecto neoplásico, con extensa necrosis y una pequeña cavitación. Metástasis pleurales y moderado derrame pleural izquierdo. Metástasis suprarrenal derecha. Lesión focal hepática hipervascular. Trombo en el interior de la vena cava.